Informe de TC de tórax

Descripción de hallazgos:
Extenso enfisema subcutáneo de la pared torácica anterior y posterior derechas, que se extiende al cuello y mediastino, y diseca los planos blandos. Fracturas costales en al menos dos puntos de la quinta (fragmento volante de 7 cm), séptima y décima, y en un punto de la primera, tercera, cuarta, sexta, octava y novena costillas derechas. Existe depression de fragmentos hacia la cavidad torácica. No se observan fracturas de las costillas izquierdas, vertebras dorsales o esternón. Árbol tráqueo-bronquial principal permeable. Moderado neumotórax anterior derecho. Condensación pulmonar de todo el lóbulo inferior derecho, parte del medio y segmento posterior del lóbulo superior, compatibles ocon contusión pulmonar. Atelectasias subsegmentarias del pulmón izquierdo. Grandes vasos mediastínicos de trayecto y calibre normal. Leve derrame pleural derecho, espontánema nte denso (34 UH). No se observa derrame pleural o neumotórax a izquierda. Corazón de tamaño normal. Tronco de la arteria pulmonar de 29 mm, dentro del rango normal.

Impresión:
Fracturas costales multiples derechas, con las características de tórax volante. Focos de contusion pulmonar derecha. Neumotórax moderado derecho. Leve hemitórax derecho. Enfisema subcutáneo de la pared torácica, cervical y neumomediastino.